INFORME DE TC DE TÓRAX
HALLAZGOS: Tráquea y bronquios principales permeables. No se observa neumotórax. No se observa neumomediastino. Estructuras vasculares mediasntínicas de trayecto y calibre normales. No se observa imagen sugerente de hematoma mediastínico. No se observa focos de contusión pulmonar. Pericardio fino. No se observa lesiones en el esqueleto visible.